TC de tórax
Hallazgos: Árbol traqueo-bronquial principal permeable. Áreas de retículo intralobulillar, bronquiolectasias por tracción y engrosamiento septal bilaterales, de predominio en las bases pulmonares y en la periferia. No se observa panalización. Numerosos nódulos pulmonares (al menos 9), el mayor de 9 mm alargado en el segmento anterior del LSD, de 5 mm también en el segmento anterior del LSD, de 5 mm en el segmento ápico-posterior del LSI y de 5 mm en la língula Superficies pleurales y pericardio sin alteraciones. Corazón levemente aumentado de tamaño. Grandes vasos mediastínicos de trayecto conservado. Ateromatosis cálcica aórtica y de arterias coronarias. No se observan linfonodos mediastínicos aumentados de tamaño. Esqueleto torácico sin alteraciones significativas.
Impresión diagnóstica: Enfermedad pulmonar difusa cortical, con escasos elementos de fibrosis, con patrón no específico. Nódulos pulmonares bilaterales de naturaleza indeterminada. Por su número, en ausencia de primario conocido, posiblemente correspondan a granulomas. Ateromatosis cálcica aórtica y de arterias coronarias.